Informe de TC de tórax
Hallazgos: Árbol traqueo-bronquial principal permeable.. Pulmones adecuadamente insuflados, sin imágenes de condensación. Pequeños nódulos de 3 mm en el lóbulo superior derecho (imagen 121 y 156). Pequeño nódulo de 2 mm en lóbulo superior izquierdo (imagen 147). Pequeñas imágenes de impactación mucosa bronquial. Superficies pleurales y pericardio sin alteraciones. Corazón de tamaño normal. Grandes vasos mediastínicos de trayecto y calibre normales. No se observan linfonodos mediastínicos comentados de tamaño. Esqueleto torácico sin lesiones destructivas ni infiltrativas evidentes. Reservorio de quimioterapia en la región pectoral derecha con extremo distal en aurícula derecha.
Impresión diagnóstica: Nódulos pulmonares de naturaleza indeterminada.